Tomografía computada de tórax

Hallazgos:
Artefacto de movimiento que limita parcialmente el estudio. Árbol traqueo-bronquial principal permeable. Tubo traqueal con extremo distal a 32 mm de la carina. Persiste el extenso foco de condensación que compromete casi completamente el LID, mientras que has regresado significativamente los restantes focos en los restantes segmentos, observando pequeños aislados en LII, LSD y LM. Nódulos de 4 mm apical (imagen 56) y anterior (imagen 124) del LSD. Neumotórax laminar derecho de predominio anterior, de menor cuantía. Resolución del neumotórax izquierdo. Derrame pleural laminar bilateral. Sendos drenajes pleurales tipo pigtail, con extremos en bases pulmonares sin cambios. Catéter venoso central de inserción periférica derecho con extremo distal en vena cava superior. Sendos catéteres yugulares con extremos distales en aurícula derecha. Sonda enteral con extremo distal infradiafragmático. No se delimitan las colecciones de la pared torácica, en particular en el lugar de la colección prepectoral derecha solo se observa aumento de atenuación difuso del plano celular subcutáneo. Resolución del enfisema de partes blandas en la pared torácica a derecha. Resto sin variaciones significativas que consignar.

Impresión diagnóstica:
Neumonía multifocal con persistencia de extenso foco lobar derecho y significativa regresión en los restantes lóbulos. Neumotórax laminar derecho de menor cuantía y resolución del neumotórax izquierdo. Derrame pleural laminar bilateral, de menor cuantía. Resolución prácticamente completa de las colecciones de la pared torácica y completa del enfisema de partes blandas. Resto sin variaciones significativas.